TC DE TÓRAX

HALLAZGOS:
Leve disminución del tamaño de la masa pulmonar del segmento apical del lóbulo superior derecho, actualmente mide 4 cm en su diámetro mayor. Se mantiene invasión del mediastino y lesiones líticas en cuerpos vertebrales adyacentes (T1, T2 y T3). Arbol traquoebronquial principal permeable a excepción de la amputación del bronquio del segmento apical del LSD por compromiso de la masa descrita. Enfisema pulmonar centrolobulillar y paraseptal. Reticulo intralobulillar, asociado a bronquiolectasias por tracción y signos de panalización de predominio periférico y de los lóbulos inferiores. Linfonodos paratraqueales y subcarinales, el mayor de 12 mm en su diámetro menor (previamente medía 14mm). No se observa derrame pleural ni neumotórax. Grandes vasos mediastínicos de trayecto y calibre normal. Ateromatosis cálcica de la aorta Corazón de tamaño normal.

IMPRESIÓN:
Control Ca pulmonar con leve disminución del tamaño tumoral y adenopatias mediast{inicas. Enfermedad pulmonar difusa con fibrosis y enfisema